Informe de TC de tórax
Descripción de hallazgos: Signos de hiperinsuflación pulmonar. Persisten la bronquiectasias bilaterales sin cambios significativos. Han regresado los signos de compromiso inflamatorio bronquial. No se han agregado focos de condensación. Opacidad nodular en la base hemitórax derecho sin cambios (imagen 102). Superficies pleurales normales, sin derrame. Corazón y grandes vasos sin variaciones. No se observan linfonodos hiliares o mediastínicos aumentados de tamaño. Estructuras óseas sin lesiones.
Impresión diagnóstica: Bronquiectasias bilaterales sin cambios. Opacidad nodular basal derecha sin variaciones.